TC de tórax
Hallazgos: Árbol traqueo-bronquial principal permeable. Derrame pleural bilateral mayor a derecha, de similar cuantía respecto a examen previo, al que se le ha agregado engrosamiento y realce pleural. Atelectasias redondas del aspecto posterior de ambos lóbulos inferiores. Bandas atelectásicas subsegmentarias, algunas subpleurales, del lóbulo medio y segmento lingular. No se observan nódulos mayores de 4 mm. Corazón de tamaño normal. Válvula aortica protésica. Presencia de finos electrodos pericárdicos. No se observa derrame pericárdico. Grandes vasos mediastínicos de trayecto y calibre normales. Cambios postquirúrgicos de revascularización coronaria. Ateromatosis de la aorta y sus ramas coronarias y troncos supraaórticos, con algunas placas calcificadas aisladas. Linfonodos mediastínicos y paratraqueales derechos superiores de hasta 10 mm. Calcificaciones hiliares derechas y subcarinales. Cambios postquirúrgicos de esternotomia con suturas metálicas continuas.
Impresión diagnóstica: Derrame pleural bilateral de aspecto organizado, asociado a la presencia de atelectasias redondas bilaterales Ateromatosis aortocoronara y de los troncos supraaórticos.